TOMOGRAFÍA COMPUTADA DE TÓRAX

DESCRIPCIÓN DE HALLAZGOS:
Vía aérea principal permeable. En el segmento superior del lóbulo inferior derecho se observa una masa sólida con pequeñas áreas hipodensas, que mide aproximadamente 47 x 39 mm, bien delimitada, determina leve disminución de volumen del lóbulo inferior y contacta la superficie pleural. No se observa nódulos pulmonares mayores de 5 mm. Opacidades reticulares subpleurales bilaterales, con leve gradiente apicobasal, asociadas a vidrio esmerilado y bronquiolectasias por tracción, no se observa panalización. Superficie pleural lisa. Líquido pleural laminar adyacente a la masa. Grandes vasos mediastínicos permeables y de calibre conservado. Troncos supraaórticos elongados. Placas de ateroma parcialmente calcificadas aórticas y en troncos supraaórticos. Corazón de tamaño conservado. Leve cantidad de líquido pericárdico. Calcificaciones coronarias. Pequeños nódulos hipodensos tiroideos bilaterales. No se observa adenopatías hiliares ni mediastínicas. Esqueleto torácico sin lesiones infiltrativas. Pequeña hernia hiatal por deslizamiento. Quistes renales derechos de aspecto simple de hasta 19 mm.

IMPRESIÓN:
Masa pulmonar del lóbulo inferior derecho, de aspecto neoplásico. Signos de enfermedad pulmonar intersticial con algunos elementos de fibrosis. Ateromatosis aortocoronaria. Pequeños nódulos tiroideos bilaterales. Hernia hiatal.